Descripción de hallazgos:
Vía aérea principal permeable. Persiste el enfisema paraseptal en los lóbulos superiores, sin cambios significativos. Ha desaparecido el nódulo de 2 mm en el segmento superior del lóbulo inferior izquierdo, descrito en examen anterior. Nódulo poligonal de 5 mm en el segmento apical de lóbulo superior derecho, sin cambios. No se observa focos de condensación ni aparición de nódulos mayores de 5 mm. Pequeñas atelectasias subsegmentarias bibasales. Superficies pleurales sin alteraciones. No se identifica derrame pleural. Corazón de tamaño conservado. Pericardio normal. Grandes vasos mediastínicos trayecto y calibre normal. No se observa linfonodos mediastínicos aumentados de tamaño. Esqueleto óseo torácico sin lesiones infiltrativas. Signos de esófago - entero anastomosis.

Impresión:
Examen sin evidencia de diseminación torácica de primario conocido. Enfisema pulmonar.